Informe de TC de tórax
Hallazgos: Tráquea y bronquios permeables, de calibre conservado. Condensación en el lóbulo inferior izquierdo que compromete principalmente los segmentos basal posterior y lateral. Moderado derrame pleural izquierdo, loculado con engrosamiento de las hojas pleurales y con componente intra-cisural. En el hemitórax derecho no se observan focos de condensación ni derrame. Grandes vasos de trayecto y calibre conservado. Corazón de tamaño normal. Pericardio sin alteraciones. Linfonodos hiliares y mediastínicos normales. No se identifican lesiones óseas.
Impresión: Condensación en el lóbulo inferior izquierdo. Derrame pleural izquierdo tabicado sospechoso de un empiema.